TC de tórax

Descripción de hallazgos:
Árbol traqueobronquial principal permeable. No se observan focos de condensación ni nódulos sospechosos. No se identifica derrame pleural ni neumortórax. Corazón de tamaño normal, sin derrame pericárdico. Grande vasos mediastínicos de calibre normal. El tronco de la arteria pulmonar mide 26 mm. Linfonodos paratraqueales inferiores, subcarinales e hiliar derecho de hasta 8 mm. No se observan lesiones óseas de aspecto agresivo.

Impresión:
Examen sin evidencia tomográfica de neumonía.